Descripción de hallazgos: Adecuada opacificación de la arteria pulmonar y sus ramas. No se observan defectos de llene de arterias pulmonares y ramas principales. Tronco de la arteria pulmonar dilatado, mide 42 mm. Se observa dilatación de ramas lobares y segmentarias de la arteria pulmonar. Dilatación de arterias bronquiales. Relación ventrículo derecho / ventrículo izquierdo igual a 1, con aplanamiento del septum . Aorta torácica sin defectos de llene, con múltiples placas de ateromatosis cálcica. Calcificaciones en arterias coronarias. Corazón de tamaño normal. Calcificaciones en el anillo de la válvula mitral. Árbol traqueo bronquial permeable. Engrosamiento bronquial bilateral. Atelectasia cicatricial del lóbulo superior derecho con numerosas bronquiectasias quísticas y áreas de ocupación del espacio aéreo y calcificaciones periféricas Focos de fibrosis pulmonar en el lóbulo superior izquierdo periféricos. Linfonodos mediastínicos levemente aumentados de tamaño.
Impresión: Examen negativo para Tromboembolismo pulmonar actual. Fibrosis pulmonar apical de predominio derecho concordante con el antecedente de TBC previa. Signos hipertensión pulmonar severa. El patrón de atenuación en mosaico puede estar dado por bronquiolitis constrictiva y/o hipertensión pulmonar.